Descripción de hallazgos: Examen técnicamente adecuado, con buena opacificación de la arteria pulmonar y sus ramas. En la arteria del segmento basal medial del lóbulo inferior derecho se observa un defecto de llene hipodenso central compatible con trombo de aspecto agudo. No se observan otros defectos de lleno del árbol arterial pulmonar compatible con trombos. El tronco de la arteria pulmonar mide 27 mm de diámetro. Cámaras cardíacas de tamaño conservado, con relación VD / VI menor a 1. Grandes vasos mediastínicos sin alteraciones. Ateromatosis aórtica. No se observan linfonodos mediastínicos ni hiliares mayores de 10 mm. Superficie pleural y pericárdica sin alteraciones relevantes. Moderado enfisema pulmonar de centro acinar y paraseptal de predominio en ambos lóbulos superiores. No se observan imágenes de condensación pulmonar ni nódulos mayores de 4 mm. Bandas atelectásicas basales derechas. Ascenso diafragmático derecho, de similar cuantía. No se observan lesiones óseas de aspecto agresivo. Osteosíntesis en húmero izquierdo
Impresión: Tromboembolismo pulmonar segmentario de aspecto agudo, sin signos de sobrecarga ventricular. Se notifica a médico tratante. Moderado enfisema pulmonar. Ateromatosis aórtica. Ascenso diafragmático derecho, sin cambios. Bandas atelectásicas basales derechas.